DESCRIPCIÓN DE HALLAZGOS:
Los cambios cicatriciales y lesiones quísticas del pulmón izquierdo no presentan variaciones significativas. Ha aparecido leve derrame pleural izquierdo. El patrón micronodular del pulmón derecho ha aumentado levemente, especialmente en el número de los nódulos visibles. No han aparecido nódulos grandes ni focos de relleno alveolar. En el mediastino los grandes vasos presentan configuración y calibre normal. No se observan linfonodos aumentados de tamaño.

IMPRESIÓN DIAGNÓSTICA:
Control de neoplasia pulmonar.